Informe de TC de tórax

Descripción de hallazgos:
Examen técnicamente adecuado, con buena opacificación de la arteria pulmonar y sus ramas. No se observan defectos de llene en el árbol arterial pulmonar compatibles con trombos. Tronco de la arteria pulmonar de 23 mm de diámetro. Cámaras cardiacas de tamaño conservado, con relación VD/VI < 1. Grandes vasos mediastínicos sin alteraciones. Leve ateromatosis aortica. No se observan linfonodos mediastínicos aumentados de tamaño. Superficies pleurales y pericardio sin alteraciones. Árbol traqueo-bronquial principal permeable. Foco de condensación basal lateral izquierdo y pequeño en segmento lingular inferior. Bandas atelectásicas bibasales. No se observan nódulos pulmonares mayores de 3 mm. Leve enfisema centrolobulillar. Esqueleto torácico sin lesiones.

Impresión:
Examen sin evidencias de tromboembolismo pulmonar. Foco de condensación basal lateral izquierdo y pequeño en segmento lingular inferior y bandas atelectásicas bibasales. Ateromatosis aortica.